Descripción de hallazgos:
Examen con adecuada opacificación del tronco de la arteria pulmonar y sus ramas. Defecto de llene periférico de la rama arterial para los segmentos basales del lóbulo inferior izquierdo. Tronco de la arteria pulmonar de calibre normal, mide 22 mm. Corazón de tamaño normal, con relación VD/VI menor a 1. Ateromatosis coronaria. Aorta y vasos supraaórticos de calibre normal, con ateromatosis. No se observa derrame pleural ni pericárdico. No se identifican linfonodos mayores de 10 mm. Vía aérea principal permeable. Leve engrosamiento bronquial. No se observan focos de condensación. Nódulo sólido de 18 mm en el segmento basal anterior del lóbulo inferior derecho (imagen 192). No se identifican lesiones óseas de aspecto agresivo. Hernia de la pared abdominal en la línea media supraumbilical, con anillo de 51 mm y saco con tejido adiposo y asas de colon transverso, sin signos de complicación.

Impresión:
Defecto de llene periférico de la rama arterial principal para los segmentos basales del lóbulo inferior izquierdo que puede corresponder a un trombo recanalizado, sin signos de sobrecarga ventricular ni de infarto pulmonar. Nódulo pulmonar en el lóbulo inferior derecho, indeterminado. Ateromatosis aortocoronaria y de vasos supraaórticos. Hernia de la línea media supraumbilical, no complicada.